Informe de TC de tórax

Descripción de hallazgos:
Árbol traqueo bronquial, principal permeable, con algunas secreciones endoluminales que se movilizan con adquisiciones post tos. Nódulo pulmonar sólido de 5 mm, ubicado en el segmento superior del lóbulo inferior izquierdo. Nódulo subpleural de 6 mm en relación al segmento antero medial del lóbulo inferior izquierdo. Nódulo basal derecho de 3 mm. Todos ellos sin cambios al comparar con examen previo. No se observan focos de condensación, derrame pleural ni neumotórax. Algunas áreas de enfisema paraseptal de predominio apical. Linfonodos mediastínicos de similares características con respecto a examen previo, el mayor de ellos hiliar izquierdo, de hasta 9 mm, permanece estable. Persisten linfonodos axilares y supraclaviculares, todos ellos menores de 10 mm, estables. Grandes vasos mediastínicos de calibre normal, la aorta ascendente mide 36 mm y el tronco de la arteria pulmonar 27 mm. Corazón de tamaño normal. No se observa derrame pericárdico. Esqueleto óseo torácico sin lesiones significativas.

Impresión:
Control de linfoma en quimioterapia, sin evidencia de recidiva. Pequeños nódulos pulmonares, estables. Ateromatosis cálcica aórtica.